Descripción de hallazgos:
Examen técnicamente adecuado, con buena opacificación de la arteria pulmonar y sus ramas. No se observan defectos de llene sugerentes de trombos. Arteria pulmonar a nivel de la bifurcación de calibre en limite normal alto, mide 29mm. Cámaras cardiacas de tamaño normal, sin desviación de septo y con relación VD/VI menor a 1. Árbol tráqueo-bronquial principal permeable. Campos pulmonares sin imágenes de condensación. Pequeños nódulos calcificados en LID. Bronquiectasias en el lóbulo inferior derecho con calcificación endobronquial en el segmento basal lateral. Enfisema centrolobulillar y paraseptal en lóbulos inferiores, mayor a derecha Dilatación de la aorta ascendente hasta 40 mm y placas de ateroma parcialmente calcificada en su lumen. Prótesis en vena cava superior desde la confluencia yugulosubclavia derecha, con lumen de 4 mm en su tercio superior por aumento de grosor de su pared, posiblemente trombosado. Ateromatosis cálcica aórtica, de troncos supraaórticos y coronaria. No se observa derrame pleural. Calcificación pleural de 13 mm basal posterior en el LID, inespecífica. No se observa linfonodos mediastínicos aumentados de tamaño. linfonodos axilares derechos levemente aumentados de tamaño Nódulo suprarrenal izquierdo de 25 mm, sugerente de adenoma, según TC de abdomen de abril del 2015.

Impresión diagnóstica:
Examen negativo para tromboembolismo pulmonar.